Informe de TC de tórax

Hallazgos:
Sonda enteral con su extremo distal dirigido a duodeno. Árbol traqueobronquial principal de calibre conservado con algunas secreciones en su interior pero no oclusivas. Nódulo en el segmento medial del lóbulo medio de 10 mm de diámetro máximo. Derrame pleural laminar derecho y de moderada cuantía a izquierda. Condensación pulmonar periferica en el lobulo inferior izquierdo. No se identifica neumotórax. Aorta torácica, arteria pulmonar y troncos arteriales supraaórticos de calibre normales y permeables. Corazón aumentado de tamaño, sin derrame pericárdico. Existen calcificaciones valvulares aórticas y en arteria coronaria izquierda. No se identifican linfoadenopatías mediastínicas.

Impresión:
Derrame pleural laminar derecho y de moderada cuantía a izquierda. Condensación periferica del lobulo inferior izquierdo, compatible con atelectasia pasiva secundaria al derrame. Nódulo pulmonar derecho de naturaleza indeterminada. Ateromatosis cálcica coronaria y valvular aórtica.